Informe de TC de tórax

Descripción de hallazgos:
Tráquea y bronquios de calibre normal, permeables. Divertículo traqueal posterolateral derecho. No se han agregado áreas de condensación. Pequeño nódulo pulmonar de 2 mm en el segmento basal anterior del lóbulo inferior derecho (imagen 176) y nódulo paracisural menor derecho, este último con aspecto de linfonodo intrapulmonar, sin cambios. No se observa derrame pleural. Corazón de tamaño normal. Arteria pulmonar de calibre normal. Aorta de calibre y trayecto normales. No hay representación de la vena yugular interna izquierda. Linfonodos retrotraqueales de hasta 10 mm y paraesofágico derecho de 8 mm, sin cambios. Pequeña hernia hiatal por deslizamiento. Pequeñas várices adyacentes al esófago distal. Muy pequeños nódulos hipodensos tiroideos. No se han agregado lesiones óseas. Signos de daño hepático crónico hipertensión portal, con lesiones focales hepáticas conocidas.

Impresión:
Adenopatías retrotraqueales sin cambios. Signos de trombosis venosa crónica yugular interna izquierda. Pequeña hernia hiatal.